Tomografía computada de tórax

Hallazgos:
Árbol traqueo-bronquial principal permeable. No se observan focos de condensación ni nódulos sospechosos. No se identifica engrosamiento ni derrame pleural. Tampoco hay signos de neumotórax. Corazón de tamaño normal. No se observa engrosamiento ni derrame pericárdico. Grandes vasos mediastínicos de trayecto y calibre conservados. No se identifican adenopatías hiliares ni mediastínicas. Esqueleto torácico sin evidencia lesión traumática reciente. Secuela de fractura del décimo arco costal derecho. Incurvación escoliótica de la columna dorsolumbar. Múltiples alteraciones vertebrales y patología degenerativa multisegmentaria, hallazgos ya visibles en estudios previos.

Impresión:
TC sin evidencia lesión traumática reciente. Secuela de fractura del décimo arco costal derecho.